TC de tórax
Antecedentes: Lumbago inflamatorio, síndrome febril, búsqueda de foco infeccioso.
Hallazgos: Vía aérea principal permeable. No se observa focos de condensación ni nódulos pulmonares sospechosos. Bandas atelectásicas bibasales. No se identifica derrame pleural. Grandes vasos del mediastino de calibre normal, permeables. Corazón de tamaño normal, no se observa derrame pericárdico. Nódulo hipodenso en el lóbulo tiroideo izquierdo de 9 mm. Linfonodos mediastínicos de tamaño normal. Algunos linfonodos hiliares derechos de hasta 9 mm. Esqueleto torácico sin lesiones traumáticas o destructivas.
Impresión: Pequeño nódulo tiroideo izquierdo.